Informe de TC de tórax
Hallazgos: Vía aérea principal permeable. No se observa condensaciones ni nódulos pulmonares. Foco de vidrio esmerilado subpleural en el segmento basal posterior del lóbulo inferior derecho, que no estaba presente en examen previo. Se han resuelto los focos de vidrio esmerilado periféricos basales izquierdos. No se observa derrame pleural. Grandes vasos mediastínicos de calibre normal. Corazón de tamaño normal. Calcificaciones coronarias, no se observa derrame pericárdico. Linfonodos mediastínicos calcificados, no se observaron adenopatías. Sin lesiones óseas de carácter agresivo. Cambios de aspecto postquirúrgico en el lecho renal izquierdo.
Impresión: Sin evidencia de diseminación torácica. Pequeño foco de vidrio esmerilado basal derecho, inespecífico.